Informe de TC de tórax

Hallazgos:
Adecuado contraste de arteria pulmonar y de ramas principales. Defecto de llene compatible con trombo en rama arterial para el lóbulo inferior derecho, con disminución de su calibre, así como de las ramas hacia distal. Finas imágenes lineales en el lumen de las ramas segmentarias basales del lóbulo inferior izquierdo. Tronco de la arteria pulmonar de calibre normal. Cámaras cardíacas de tamaño conservado, con una relación VD-VI menor a uno. Resto del estudio no muestra variaciones significativas.

Impresión:
Hallazgos compatibles con tromboembolismo pulmonar crónico de los lóbulos inferiores. Resto del examen sin cambios.